Informe de TC de tórax

Hallazgos:
Árbol traqueo-bronquial principal permeable. No se observan focos de condensación. Pequeñas bandas atelectásicas subsegmentarias basales bilaterales de aspecto residuales. Leves cambios fibrosos en la base del pulmón derecho. La masa pulmonar izquierda de la língula ha aumentado de tamaño, mide 40 x 39 mm en el eje axial, pero se ha extendido también hacia superior en inferior siguiendo en contorno del mediastino. Han aparecido numerosos nódulos y masas pleurales de diferentes tamaños, desde 5 hasta 35 mm asociado a leve derrame pleural, Ha aumentado el número y tamaño de las adenopatías que se ubican principalmente a izquierda. La adenopatía subcarinal no presenta cambios. Adenopatía supraclavicular izquierda de 10 mm, sin cambios. Corazón de tamaño normal. Leve derrame pericárdico. Grandes vasos mediastínicos de trayecto y calibre normales. Ateromatosis cálcica de la aorta. Pequeña lesión de aspecto no agresivo de 8 mm en pared lateral del 5° arco costal izquierdo. Nódulo tiroideo derecho de 8 mm.

Impresión:
Control de neoplasia pulmonar que muestra aumento de tamaño de la lesión principal y metástasis pleurales. Adenopatías hiliares y mediastínicas de mayor tamaño que en examen anterior. Ateromatosis cálcica aórtica.